DESCRIPCIÓN DE HALLAZGOS: Artefacto de movimiento los segmentos inferiores. Tráquea y bronquios principales permeables, de calibre normal. Bronquiectasias y bronquiolectasias periféricas de predominio en segmentos apicales de lóbulos superiores y en menor medida en segmentos basales y posteriores de lóbulos inferiores. Se asocia a opacidades reticulares y disminución del volumen pulmonar. Áreas de relleno alveolar en el segmento apical del lóbulo superior derecho y segmento apicoposterior del lóbulo superior izquierdo. Tenue vidrio esmerilado en segmentos basales de lóbulos inferiores. No se observa derrame pleural ni neumotórax. No se observa linfonodos mediastínicos mayores de 10 mm. Linfonodos calcificados subcarinales de hasta 8 mm. Corazón de tamaño normal. Sin derrame pericárdico. Calcificación de vasos coronarios. Stent en arteria DA. Dilatación del tronco la arteria pulmonar, mide hasta 23 mm. Dilatación aneurismática de la aorta descendente, mide 36 mm. Ateromatosis calcificada de aorta y vasos supraaórticos. Osteopenia difusa. Cambios degenerativos de columna vertebral. Cifosis dorsal. Acuñamiento del cuerpo vertebral T9 y fracturas por compresión de los cuerpos vertebrales T12 y L1.
IMPRESIÓN DIAGNÓSTICA: Signos de enfermedad pulmonar intersticial difusa fibrosante, con patrón indeterminado UIP. Áreas de relleno alveolar en lóbulos superiores y en vidrio esmerilado lóbulos inferiores que podría estar en contexto de un proceso inflamatorio infeccioso agregado. Hallazgos descritos corresponden a un patrón indeterminado para neumonía por covid-19. Linfonodos calcificados subcarinales. Dilatación aneurismática aorta descendente. Dilatación del tronco arteria pulmonar. Ateromatosis aortocoronaria de vasos supraaórticos. Acuñamiento del cuerpo vertebral T9 y fracturas por compresión de los cuerpos vertebrales T12 y L1.